Hallazgos: Aorta torácica permeable y de calibre normal en todos sus segmentos, con calibre máximo de 37 mm en aorta ascendente. Presenta placas ateromatosas mixtas, en su mayoría hipodensas y en arco y aorta descendente, que determinan leve engrosamiento parietal y sin variación significativa respecto a estudio del 2014. En particular no se identifican actualmente imágenes sugerentes de hematoma intramural, ulceras penetrantes ni flaps de disección en segmento torácico. Troncos vasculares supraaórticos de origen convencional, con placas ateromatosas mixtas y algo elongados, sin estenosis significativas. Tronco de la arteria pulmonar de 25 mm de diámetro. Corazón de tamaño normal. Calcificaciones en arterias coronarias. Pericardio fino, sin derrame. No se observa derrame pleural. Linfonodos paratraqueales inferiores derechos de hasta 13 mm, sin cambios. Vía aérea central principal permeable. No se observa focos de condensación ni nódulos sospechosos. Nódulo de 6 mm en segmento basal posterior del lóbulo inferior izquierdo, sin cambios respecto a estudio de 2014 y que dado su estabilidad sugiere benignidad. Atelectasia cicatricial y bronquiectasias del segmento apical y posterior del lóbulo superior derecho. Atelectasias subsegmentarias bibasales. Algunos elementos de fibrosis en el lóbulo inferior derecho, adyacentes a cambios osteodegenerativos de la columna dorsal. Esqueleto torácico sin lesiones agresivas.
Impresión diagnóstica: Estudio sin signos sugerentes de síndrome aórtico agudo en evolución en segmento torácico. Atelectasia cicatricial del lóbulo superior derecho. Adenopatias paratraqueales inferiores derechas, sin cambios. Ateromatosis aortocoronaria y de vasos supraaórticos.